Hallazgos:
Adecuada permeabilidad y calibre de arteria pulmonar a nivel del tronco, ramas principales y segmentarias sin evidencias de trombosis. Corazon de tamano normal sin derrame pericardico No hay adenopatias Campos pulmonares de transparencia conservada sin imágenes de condensación ni nodulos. No hay derrame pleural